TC de tórax

Hallazgos:
Árbol traqueo-bronquial principal permeable. Pulmones sin imágenes de condensación ni nódulos. Retículo subpleural pulmonar bilateral de predominio basal, asociado a aisladas bronquiolectasias por tracción, sin panalización, de leve menor cuantía que en examen previo. Superficies pleurales y pericardio sin alteraciones. Corazón de tamaño normal. Placas calcificadas en arterias coronarias. Grandes vasos mediastínicos de trayecto y calibre normales. Tronco de la arteria pulmonar de 24 mm de diámetro. No se observa linfonodos mediastínicos aumentados de tamaño. Leve ascenso del fondo gástrico a la cavidad torácica compatible con una hernia hiatal. Esqueleto torácico sin lesiones. Reservorio de quimioterapia subcutáneo pectoral derecho, con extremo distal de catéter en vena cava superior.

Impresión:
Sin evidencias de diseminación de primario conocido. Enfermedad pulmonar difusa con patrón indeterminado, de leve menor cuantía. Ateromatosis coronaria. Hernia hiatal.